Informe de TC de tórax

Descripción de hallazgos:
Árbol tráqueo-bronquial principal permeable. Grandes vasos mediastínicos de trayecto y calibre normal. Derrame pleural bilateral de leve cuantía asociado a fenómenos atelectasicos bibasales. Se observan múltiples adenopatías retrocrurales, periesofágicas y cervicales inferiores izquierdas de hasta 18 mm de diámetro. Corazón de tamaño normal

Impresión diagnóstica:
Derrame pleural bilateral de leve cuantía asociada a fenómenos atelectasicos bibasales. Adenopatías retrocrurales, periesofágicas y cervicales inferiores izquierdas.